TC de tórax

Hallazgos:
Árbol traqueo-bronquial principal permeable. Enfisema paraseptal y centrolobulillar más acentuado en los segmentos posteriores de ambos lóbulos superiores y segmentos superiores de los lóbulos inferiores, sin cambios. Hacia ambos ápices de identifican algunas bulas, la mayor de ellas a izquierda de 32 mm, sin cambios. Persiste banda de aspecto cicatricial en el LSD. Opacidad pulmonar focal de 9 mm (imagen 60) en el segmento posterior del LSD, sin cambios. Nódulo calcificado de 3 mm en el segmento posterior del LSD, benigno. No se observan imágenes de condensación. Superficies pleurales y pericardio sin alteraciones. Corazón de tamaño normal. Grandes vasos mediastínicos de trayecto y calibre normales. Ateromatosis cálcica de la aorta. Linfonodos mediastínicos menores a 10 mm. Nódulo tiroideo izquierdo de 9 mm. Esqueleto torácico sin lesiones traumáticas ni infiltrativas evidentes.

Impresión:
Enfisema pulmonar, sin cambios respecto a estudio previo. Pequeña opacidad en el LSD, sin cambios. Nódulo tiroideo izquierdo. Ateromatosis aórtica.